Tomografía computada de tórax
Antecedentes clínicos: Obs. TEP. Hallazgos Examen técnicamente adecuado, con buena opacificación de la arteria pulmonar y sus ramas. Defecto de llene central con ángulos agudos en relación a la pared del vaso desde la bifurcación de la arteria pulmonar con extensión bilateral a ambas ramas principales determinando oclusión completa de la arteria lobar inferior izquierda, superior derecha e interlobar y oclusión parcial de la arteria lobar inferior derecha y superior izquierda. Tronco de la arteria pulmonar de 33 mm de diámetro. Cardiomegalia a expensas del ventrículo derecho, con relación VD/VI mayor a 1 y septo interventricular de convexidad izquierda. No se visualiza derrame pericárdico. Grandes vasos mediastínicos sin alteraciones. Ateromatosis cálcica aórtica Linfonodos mediastínicos aumentados de tamaño de las cadenas paratraqueal derecha e hiliar izquierda de hasta 15 mm Árbol traqueo-bronquial principal permeable. Condensaciones periféricas bilaterales forma de cuña compatibles con infartos parenquimatosos Esqueleto torácico sin lesiones traumáticas ni infiltrativas evidentes.
Impresión: Extenso tromboembolismo pulmonar reciente que compromete la bifurcación de la arteria pulmonar con extensión a ambas ramas principales, según lo descrito, asociado a signos de sobrecarga ventricular derecha. Signos de hipertensión pulmonar. Condensaciones compatibles con infartos pulmonares bilaterales. Linfonodos aumentados de tamaño.